Hallazgos:
Vía aérea principal permeable. No se observa focos de condensación. No se observa derrame pleural. Grandes vasos mediastínicos de calibre conservado. Corazón de tamaño normal. Linfonodos mediastínicos de tamaño normal. Algunos linfonodos axilares y supraclaviculares bilaterales de hasta 10 mm.

Impresión diagnóstica:
Examen sin hallazgos significativos.